TC de tórax

Descripción de hallazgos:
Árbol traqueo-bronquial principal permeable. Leve engrosamiento de paredes bronquiales bilateralmente. Pulmones sin imágenes de condensación ni nódulos sospechosos. Foco en vidrio esmerilado en lóbulo inferior izquierdo, de predominio en segmento basal posterior. Atelectasia subsegmentaria lingular inferior. Superficies pleurales y pericardio sin alteraciones. Corazón de tamaño normal. Grandes vasos mediastínicos de trayecto y calibre normales. Presencia de escaso tejido tímico en mediastino anterior. No se observan linfonodos mediastínicos mayores de 10 mm. Esqueleto torácico sin lesiones traumáticas ni infiltrativas evidentes. Algunos divertículos en segmentos visibles de colon. Pequeños focos de adelgazamiento del parénquima renal bilateral de aspecto cicatricial.

Impresión diagnóstica:
Foco en vidrio esmerilado en lóbulo inferior izquierdo, que puede ser de origen inflamatorio o hemorrágico